INFORME DE TC DE TÓRAX
HALLAZGOS: Vía aérea central principal permeable. No identifico focos de condensación. Nódulo pulmonar aplanado y adosado a la cisura menor en lóbulo medio de 12 mm (imagen 126) Opacidades en vidrio esmerilado bilateral de distribución predominante de peribroncovascular, con mayor compromiso de lóbulos superiores, lóbulo medio, língula y segmentos basales de los lóbulos inferiores. Se asocia disminución del volumen pulmonar y numerosas bronquiectasias y bronquiolectasias por tracción que muestran similar distribución. No se aprecia panalización. Elementos de sutura en pulmón derecho. Quiste aéreo de pared fina de 17 mm de ubicación basal medial en lóbulo inferior izquierdo, inespecífico. Corazón de tamaño normal. Pericardio sin derrame. No se observa derrame pleural. Calcificación pleural derecha, inespecífica. Tronco de la arteria pulmonar dilatado, mide 37mm. Aorta torácica de calibre conservado, sin calcificación significativa. Troncos vasculares supraaórticos elongados. Linfonodos mediastínicos menores de 10 mm. Esqueleto torácico sin lesiones infiltrativas evidentes. Secuelas consolidadas de fracturas del séptimo y octavo arco costal derecho. Angiomiolipoma renal izquierdo 16 mm.
IMPRESIÓN: Enfermedad pulmonar intersticial difusa inconsistente con UIP, con patrón compatible con neumonitis por hipersensibilidad con elementos de fibrosis. Las opacidades en vidrio esmerilado pueden darse en contexto de actividad inflamatoria de la enfermedad pulmonar difusa conocida. Un proceso infeccioso sobreagregado si bien parece poco probable, no es posible descartar. Nódulo pulmonar derecho indeterminado. Dilatación del tronco de la arteria pulmonar que sugiere hipertensión pulmonar.